Informe de TC de tórax

Hallazgos:
Tráquea y bronquios principales permeables y de calibre conservado. Banda lineal de aspecto residual en el lóbulo medio. Bandas lineales posiblemente también residuales o atelectasia subsegmentaria en el lóbulo inferior izquierdo. En el pulmón izquierdo se visualizan tres pequeños nódulos pulmonares en el lóbulo inferior que se ubican dos de ellos en el segmento posterior y uno en el segmento antero medial, que miden 5, 5 y 3 mm. No se observan otros nódulos. Superficies pleurales normales. Ateromatosis aórtica. Corazón de tamaño normal. Contornos hiliares y mediastínicos sin alteraciones.

Impresión diagnóstica:
Pequeños nódulos pulmonares izquierdos de aspecto tomográfico indeterminado. Se sugiere control diferido en un plazo de 12 meses. Ateromatosis aórtica. Opacidades lineales que pueden corresponder a bandas atelectásicas o residuales basales.